Hallazgos:
Árbol tráqueo-bronquial principal permeable. Pulmones regularmente insuflados, sin imágenes de condensación. Atelectasias subsegmentarias bibasales y fenómenos hipoventilatorios posteriores. Pequeños focos de opacidades en vidrio esmerilado, en la región anterior probablemente secundarios a focos de contusion. No se observa derrame pleural. No se observa linfonodos mediastínicos aumentados de tamaño. Corazón de tamaño normal. Grandes vasos mediastínicos de trayecto y calibre normal. No se observa rasgos de fractura evidentes.

Impresión:
Pequeños focos de contusión pulmonar a derecha. Atelectasias subsegmentarias bibasales